Tomografía computada de tórax

Descripción de hallazgos:
Pulmón derecho transplantado, con hiperinsuflación compensatoria y atelectasias basales con leve disminución de volumen del lóbulo medio y del lóbulo inferior, sin cambios respecto a examen previo. Fibrosis pulmonar avanzada en el pulmón izquierdo, con significativa disminución de volumen, panalización y bronquiectasias por tracción, sin cambios repsecto a exmen previo. El tronco de la arteria pulmonar principal mide 30 mm. En el tronco de la arteria pulmonar izquierda aun se observa imagen concordante con trombo excéntrico, con calcificaciones periféricas, de aspecto crónico, que se extiende hacia las ramas del lóbulo inferior, que impresiona no presentar cambios respecto a diciembre 2011 (este examen es sin contraste) Los vasos pulmonares derechos se observan de calibre conservado y el sitio de anastomosis de las arterias pulmonares es amplio. Corazón con dilatación de cavidades derechas. Signos de leve a moderado derrame pericárdico con densidad promedio 45 UH, compatible con hemopericardio. Linfonodos mediastínicos de calibre normal. Sin variaciones respecto a examen de diciembre 2011.

Impresión diagnóstica:
Leve a moderado hemopericardio. Fibrosis pulmonar, sin cambios respecto a examen previo. Trasplante pulmonar derecho. Tromboembolismo pulmonar crónico izquierdo, que impresiona sin variaciones respecto a examen previo. Aumento leve de calibre de la arteria pulmonar y sobrecarga de cavidades derechas.